Descripción de hallazgos: Árbol traqueo-bronquial principal permeable. Corazón de tamaño normal. No se observa derrame pericárdico. Grandes vasos mediastínicos de trayecto y calibre normales. No se observan linfonodos mediastínicos aumentados de tamaño. No se observan imágenes de condensación ni nódulos mayores de 3 mm. Superficie pleural sin alteraciones. Hernia de Bochdalek izquierda. Esqueleto torácico sin lesiones.
Impresión: Estudio sin hallazgos significactivos